Hallazgos:
Árbol traqueo-bronquial principal permeable. Foco de condensación-atelectasia en el segmento basal posterior del LID y en el segmento ápicoposterior y língula del LSI. Leve derrame pleural bilateral. No observa neumotórax ni derrame pericárdico. Ya no se visualizada el tejido tímico en el mediastino anterior. Leve neumomediastino anterior, que pudiese estar en el contexto de postquirúrgico reciente. Corazón de tamaño normal. Grandes vasos mediastínicos de trayecto y calibre normales. No se observan linfonodos mediastínicos aumentados mayores a 10 mm. Algunos linfonodos axilares calcificados sin variación. Esqueleto torácico sin lesiones. Clips quirúrgicos lecho vesicular.

Impresión:
Cambios postquirúrgicos de timectomía reciente. Foco de condensación - atelectasia en el lóbulo inferior derecho y lóbulo superior izquierdo. Leve derrame pleural bilateral.